Tomografía computada de tórax

Hallazgos:
Árbol traqueo bronquial principal permeable. Estenosis relativa del bronquio del lóbulo superior derecho, con disminución de volumen del mismo. En el parénquima pulmonar no se observa signos de compromiso intersticial ni masas pulmonares. Nódulo subpleural de 3 mm en el segmento lateral del lóbulo medio. Se advierte un aumento del calibre de las estructuras vasculares pulmonares en las regiones subpleurales, hay aumento relativo del calibre de las venas pulmonares de los lóbulos superiores. No se observa adenopatias mediastínicas. Aorta y arteria pulmonar de calibre normal. Corazón levemente aumentado de tamaño. No observo calcificaciones pericárdicas ni derrame. Los cortes que incluyen abdomen muestran esplenomegalia y presencia de abundantes colaterales venosas espleno renales y signos de daño hepático crónico.

Impresión diagnóstica:
El aumento de calibre de los vasos subpleurales podría estar en el contexto de síndrome hepato pulmonar. Signos de hipertensión porta y colaterales porto sistémica a nivel abdominal, eventualmente estudiar dirigidamente con tomografía computada de abdomen. Bronco estenosis del bronquio lobar superior derecho.